TOMOGRAFÍA COMPUTADA DE TÓRAX
DESCRIPCIÓN DE HALLAZGOS: Árbol tráqueo-bronquial principal permeable. Foco de condensación en el segmento superior del lóbulo inferior izquierdo y segmento basal de este lóbulo. También se observa foco de condensación en el segmento basal posterior del lóbulo inferior derecho. Numerosas densidades centrolobulillares con configuración en árbol en brote, en ambos pulmones. No se observa derrame pleural. Pequeñas adenopatías en el hilio derecho. Estructuras vasculares mediastínicas sin alteraciones, salvo algunas placas calcificadas en las paredes aórticas. Cámaras cardíacas de tamaño normal. Sonda enteral avanzada hasta abdomen.
IMPRESIÓN: Imágenes compatibles con focos neumónicos y bronquiolitis infecciosa.